HALLAZGOS: Árbol tráqueo-bronquial principal permeable. Discreta irregularidad y aumento de grosor focal de la pared anterior de la traquea proximal, posiblemente secuela de traqueostomía. Grandes vasos mediastínicos de trayecto y calibre normal. Pulmones bien insuflados, sin imágenes de condensación. No se observa nodulos o masas pulmonares sospechosas. No se observa linfonodos mediastínicos aumentados de tamaño. Corazón de tamaño normal. Sonda enteral con su extremo distal en cuerpo gástrico. Esqueleto óseo sin lesiones traumáticas ni destructivas.
IMPRESIÓN DIAGNÓSTICA: Sin imágenes sugerentes de lesión neoplásica en tórax